Informe de TC de tórax

Hallazgos:
Los nódulos pulmonares bilaterales algunos de ellos calcificados y otros adosados a la superficie pleural, no han variado. No han aparecido nuevos nódulos pulmonares. El árbol tráqueo bronquial principal se observa permeable. Abundantes placas calcificadas en las paredes aórticas. No se observan linfonodos mediastínicos aumentados de tamaño. Cámaras cardíacas de tamaño normal. No se observa derrame pleural.

Impresión:
Nódulos pulmonares bilaterales sin cambios.